Hallazgos:
Cánula de traqueostomía bien posicionada. Pulmones poco insuflados, extensa consolidación de lóbulo inferior derecho y consolidaciones parcheadas de lóbulos inferiores. Focos de consolidación de lóbulo superior izquierdo. No observo lesiones pulmonares cavitadas. Sonda enteral por esófago torácico con extremo distal dirigido al abdomen. Catéter venoso subclavio izquierdo con extremo distal en vena cava superior. Neumotórax derecho de carácter leve. En el mediastino no observo hematoma, la aorta torácica es de calibre normal. La arteria pulmonar de calibre conservado. Corazón de tamaño normal. No hay derrame pericárdico. Derrame pleural derecho leve. Tubo pleural intercostal derecho con extremo distal dirigido hacia el vértice derecho, en situación aparentemente intrapulmonar. Fracturas costales derechas múltiples, poco desplazadas, y fractura de los arcos posteriores de la primera a la octava costillas izquierdas. Fractura conminuta de la escápula derecha. En los cortes del hemiabdomen superior se advierte un importante aumento de volumen de la glándula suprarrenal derecha, conformando una masa de aproximadamente 3 cm, y un cálculo calicilar derecho.

Impresión diagnóstica:
Condensación de lóbulo inferior derecho, con componente atelectásico y del lóbulo superior izquierdo. Derrame pleural derecho moderado. Neumotórax derecho. Masa suprarrenal derecha. Múltiples fracturas costales y fractura conminuta de la escapula derecha, fractura clavicular derecha cabalgada.